Informe de TC de tórax

Hallazgos:
Raíz aórtica de calibre normal (diámetro máximo 38 mm en la porción sinusal). Aorta ascendente de 36 mm, sin alteraciones parietales. Arco aórtico de calibre normal. Arteria innominada y carótida izquierda permeables, sin alteraciones parietales. Arteria subclavia izquierda ocluida en origen, puente carotídeo subclavio izquierdo permeable. Prótesis de la aorta torácica desde arco aórtico medio hasta el tercio medio de aorta torácica descendente, con elementos metálicos indemnes. En el lumen expandido no se observan signos de filtración, y el diámetro máximo es de 40 mm, el sitio de anclaje distal se encuentra incompletamente adosado a pared. Disección residual corta de la aorta torácica descendente distal, con diámetro máximo de este nivel. 37 mm a este nivel. No se observan disección en la unión toracoabdominal ni en el segmento abdominal de la aorta. El segmento de la aorta abdominal que fue incluido el estudio se observa tronco celíaco, arteria mesentérica superior y arterias renales permeables, y endoprótesis de aorta abdominal distal, y en la arteria ilíaca, aparente oclusión de arteria ilíaca derecha. No observo derrame pleural ni pericárdico.

Impresión:
Endoprótesis de aorta torácica, puente carótida subclavio izquierdo permeable. Disección residual corta de la aorta torácica descendente a distal a la prótesis.